Tomografía computada de tórax
Hallazgos: Árbol tráqueo-bronquial principal permeable. No se identifica focos de condensación. Pequeño nódulo sólido de 3 mm, en el segmento basal-lateral del lóbulo inferior derecho (imagen 207), sin cambios. No han aparecido nuevos nódulos. Grandes vasos mediastínicos de calibre y trayecto conservado. Corazón de tamaño normal. Pericardio sin alteraciones. No se observa derrame pleural. No se observa linfonodos mediastínicos aumentados de tamaño. Esqueleto torácico sin lesiones óseas traumáticas ni infiltrativas evidentes.
Impresión: Pequeño nódulo pulmonar derecho de naturaleza indeterminada, sin cambios.